Informe de TC de tórax

Hallazgos:
Árbol traqueo-bronquial principal permeable. Leve engrosamiento bronquial difuso. Pulmones adecuadamente insuflados. Se identifican pequeña condensación del segmento basal lateral del lóbulo inferior izquierdo. Atelectasias lineales en ambas bases pulmonares. No se observan nódulos pulmonares mayores de 5 mm de diámetro. Leve enfisema centrolobulillar y paraseptal de ambos lóbulos superiores, el cual es de leve mayor cuantía a derecha. Retículo subpleural bilateral en ambos lóbulos inferiores. No se observa derrame pleural. Pericardio sin alteraciones. Corazón de tamaño normal. Ateromatosis aorto-coronaria calcificada. Grandes vasos mediastínicos de trayecto y calibre normales. Tronco de la arteria pulmonar de 27 mm de diámetro. No se observan linfonodos mediastínicos aumentados de tamaño. Esqueleto torácico con cambios degenerativos, sin lesiones traumáticas ni destructivas.

Impresión diagnóstica:
Pequeña condensación en el lóbulo inferior izquierdo. Ateromatosis aortoilíaca calcificada. Leve enfisema centrolobulillar y paraseptal bilateral. Leve retículo subpleural en ambos lóbulos inferiores.